TC de tórax

Antecedentes:
Colangiocarcinoma.

Hallazgos:
Vía aérea permeable de calibre conservado. Opacidad focal nodular en vidrio esmerilado en el segmento superior del lóbulo inferior derecho adyacente a la cisura de 19 mm. Leve retículo periférico bibasal. Quiste del espacio aéreo aislado en el lóbulo inferior derecho. No se observan nódulos sospechosos. Superficies pleurales normales. Aorta de trayecto y calibre conservado. Placas de ateroma la pared aórtica. Aumento de calibre de la arteria pulmonar, mide 33 mm. Corazón de tamaño normal. Linfonodos hiliares y mediastínicos normales. Esófago de grosor conservado. Estructura ósea sin lesiones destructivas o infiltrativas.

Impresión diagnóstica:
Examen sin hallazgos sugerentes de diseminación en el tórax. Opacidad focal nodular en vidrio esmerilado del lóbulo inferior derecho que se sugiere controlar.